TC de tórax

Hallazgos:
Vía aérea principal permeable. No se observa focos de condensación. Leve a moderado derrame pleural derecho y laminar izquierdo, con densidad de agua. Atelectasia parcial del lóbulo inferior derecho. No se observa neumotórax. Grandes vasos mediastínicos de calibre conservado. Corazón de tamaño normal. Leve cantidad de líquido pericárdico. Catéteres centrales bilaterales, a izquierda con extremo en vena cava superior y a derecha con extremo en aurícula derecha. No se observa adenopatías. Sonda enteral avanzada a abdomen. No se observa lesiones óseas destructivas. Leve ascitis y mínimo neumoperitoneo.

Impresión:
Derrame pleural bilateral mayor a derecha. Atelectasia parcial del lóbulo inferior derecho.